TC DE TÓRAX
DESCRIPCIÓN DE HALLAZGOS: Árbol traqueo-bronquial principal permeable. No se observa foco de condensación, ni nódulos. Derrame pleural izquierdo laminar y banda atelectásica en el LII. Corazón de tamaño normal. Grandes vasos mediastínicos de calibre y trayecto conservado. No se observa linfonodos mediastínicos mayores a 10 mm. Esqueleto torácico sin lesiones destructivas ni infiltrativas.
IMPRESIÓN: Sin hallazgos de diseminación en tórax de primario conocido. Derrame pleural laminar izquierdo.